TC de tórax

Hallazgos:
Árbol traqueo bronquial principal permeable. Bronquiectasias cilíndricas en segmento apical del lóbulo superior derecho, língula y en segmentos basales de lóbulos inferiores. No se observan signos inflamatorios. Atelectasia parcial del lóbulo medio sin factor obstructivo bronquial. Pulmones sin focos de condensación. Bandas pleuroparenquimatosas biapicales cicatriciales y nódulo subpleural izquierdo de 5mm con patrón de calcificación benigno (imagen 74). Nódulo pulmonar basal derecho de 7 mm, con atenuación en vidrio esmerilado y de contorno parcialmente definido (imagen 265) Banda atelectásica lingular inferior. Calcificación pleural en cúpula diafragmática izquierda de 10 x 8 mm. Pericardio sin alteraciones. Corazón de tamaño normal. Grandes vasos de trayecto y calibre normales, calcificaciones parietales en aorta ascendente, arco aórtico, arteria pulmonar izquierda y derecha, arteria coronaria izquierda y en nacimiento de coronaria derecha. Destaca linfonodo calcificado en ventana aortopulmonar de 2 mm, linfonodo paratraqueal inferior derecho de 6.6 mm y linfonodo subaórtico de 8 mm. Resto de tamaño menor. Espondilosis multisegmentaria dorsal. Quistes hepáticos y renal izquierdo.

Impresión:
Pequeño nódulo pulmonar basal derecho inespecífico. Atelectasia parcial del lóbulo medio. Bronquiectasias cilíndricas sin cambios inflamatorios.